Tomografía computada de tórax

Hallazgos:
Tubo traqueal con extremo cercano al cricoides. Secreciones en la tráquea. Se ha instalado catéter de drenaje pleural en ambos hemitórax. Ha disminuido significativamente al derrame, que es laminar en este estudio. La atelectasia y condensación de los lóbulos inferiores persisten sin variaciones significativas. No han aparecido focos de condensación. Tenue aumento atenuación en vidrio esmerilado bilateral que estaba presente previamente, posiblemente en el contexto congestión pulmonar. Grandes vasos mediastínicos sin cambios. Corazón aumentado de tamaño a expensas del VI. Aterosclerosis aórtica y coronaria. Linfonodos mediastínicos levemente aumentados de tamaño. Edema de la partes blandas superficial en el tórax. Líquido libre intraabdominal.

Impresión:
Disminución significativa del derrame pleural bilateral. Atelectasia y condensación en lóbulos inferiores sin cambios significativos. Cardiomegalia.